TC DE TÓRAX

HALLAZGOS:
Árbol tráqueo bronquial principal permeable. Enfisema paraseptal y centro lobulillar bilateral de predominio en lóbulos superiores asociado a bulas apicales de hasta 52 mm. Opacidad focal del lóbulo superior derecho, de contorno irregular y con calcificaciones de aspecto cicatricial, sin cambios en comparación a examen previo. En el segmento posterior del lóbulo superior derecho (imagen 52) se observa una opacidad focal de 5 mm. de diámetro de contorno irregular, sin calcificaciones, sin cambios significativos en comparación a examen previo. No se observan imágenes de condensación. Superficies pleurales lisas. Pericardio sin alteraciones. Corazón de tamaño normal. Grandes vasos mediastínicos de calibre y trayecto conservado. No se observan linfonodos mediastínicos aumentados de tamaño. Esqueleto torácico sin lesiones óseas infiltrativas evidentes. Espondilosis de vértebras lumbares superiores. Múltiples lesiones hipodensas de aspecto quístico en el hígado, sin cambios.

IMPRESIÓN DIAGNÓSTICA:
Moderado enfisema pulmonar. Opacidades de aspecto cicatricial en el lóbulo superior derecho sin cambios.